Tomografía computada de tórax
Hallazgos: Vía aérea principal permeable. No se observa focos de condensación. Los nódulos pulmonares que se controlan permanecen estables en número y tamaño desde 2015, no han aparecido otros nódulos. No se observa derrame pleural. Grandes vasos mediastínicos permeables y de calibre normal. Corazón de tamaño normal, no se observa derrame pericárdico. Pequeña hernia hiatal por deslizamiento. No se identificaron adenopatías. Densas calcificaciones mamarias a derecha. Sin lesiones óseas de carácter agresivo.
Impresión: Hernia hiatal.